Tomografía computada de tórax
Hallazgos: Árbol traqueo-bronquial principal permeable. No se observa focos de condensación. Persisten pequeños nódulos pulmonares sólidos de 2 mm en el segmento anterior del lóbulo superior derecho (189) y segmento basal lateral del lóbulo inferior izquierdo (336), sin cambios de tamaño respecto a examen previo. No han aparecido nuevos nódulos pulmonares Pleura y pericardio sin alteraciones. Corazón de tamaño normal. Persiste extenso trombo tumoral ya conocido que ocluye completamente el lumen de la vena cava inferior, insinuado en aurícula derecha. Se acompaña de dilatación de las venas ácigos-hemiacigos y de venas periesofágicos, con fino trombo en el lumen de la vena ácigos infradiafragmática, sin variaciones significativas respecto a examen previo. No se observa linfonodos mediastínicos mayores de 10 mm. Esqueleto torácico sin lesiones traumáticas ni infiltrativas.
Impresión: Pequeños nódulos pulmonares, estables en número y tamaño. Trombosis tumoral de la vena cava inferior, con extensión hacia la aurícula derecha.